Informe de TC de tórax

Hallazgos:
Árbol tráqueo-bronquial principal permeable. Grandes vasos mediastínicos de trayecto y calibre normal. Destaca discreta elongación del tronco arterial braquiocefálico derecho, sin cambios. Pulmones bien insuflados, sin evidencias de condensación. Nódulo calcificado de 6 mm. en el segmento apical del lóbulo superior del pulmón derecho. Pequeños nódulos de 2 mm. en el segmento superior del LID y en el segmento anterior del LSD, estable en tamaño. Fina banda atelectásica anterior derecha. Densidades subpleurales en lingula y ambos lóbulos inferiores de aspecto hipoventilatorias. No se observa linfonodos mediastínicos mayores a 10 mm. Corazón de tamaño normal. No se observa derrame pericárdico. Glándula tiroidea aumentada de tamaño y heterogénea, sin variación significativa en comparación a examen previo.

Impresión diagnóstica:
Examen sin evidencias de diseminación intratorácica de su enfermedad de base. Bocio multinodular, sin variación significativa.